HALLAZGOS:
Árbol traqueo-bronquial principal permeable. Pulmones sin imágenes de condensación ni nódulos sospechosos. Atelectasisas subsegmantarias bibasales. Superficies pleurales y pericardio sin alteraciones. Corazón de tamaño normal. Tronco de la arteria pulmonar de 31 mm de diámetro, aumentado. Restantes vasos mediastínicos de trayecto y calibre normales. No se observan linfonodos mediastínicos aumentados de tamaño. Esqueleto torácico sin lesiones traumáticas ni infiltrativas evidentes.

IMPRESIÓN:
Aumento del calibre del tronco de la arteria pulmonar, que puede estar en contexto de hipertensión pulmonar. Atelectasias subsegmentarias bibasales.